Tomografía computada de tórax
Hallazgos: En el parénquima persiste un patrón de enfermedad intersticial que se caracteriza por la presencia de opacidades lineales gruesas irregulares, patrón perilobulillar, aumento de densidad en vidrio esmerilado y foco de condensación tanto de distribución central como periférica, estos últimos más destacados en las regiones inferiores de ambos pulmones. Se asocian a dilatación y distorsión del contorno de los bronquios en el espesor de las condensaciones descritas. Al comparar con examen previo de enero del 2011 ha disminuído la dilatación bronquial y en las regiones inferiores ha evolucionado las opacidades en vidrio esmerilado a focos de consolidación y retracción. En las regiones superiores ha disminuido el reticulado y hay un leve aumento de las opacidades en vidrio esmerilado. No se observa derrame pleural. Grandes vasos de trayecto y calibre conservado. Pericardio sin alteraciones. Linfonodos mediastínicos levemente aumentados de tamaño, sin cambios al comparar con estudio anterior.
Impresión: Enfermedad pulmonar intersticial con patrón de neumonía organizada y signos de fibrosis pulmonar, con evolución a focos de consolidación en lóbulos inferiores y leve mayor compromiso en vidrio esmerilado en las regiones superiores.